Informe de TC de tórax

Hallazgos:
Árbol tráqueo-bronquial principal permeable. La aorta ascendente mide 39 mm y la descendente 30 mm. El tronco de la arteria pulmonar mide 35 mm. Ateromatosis calcica aortica y coronaria. Pulmones bien insuflados. Áreas de fibrosis caracterizados por retículo periférico y bronquiolectasias por tracción de predominio periférico y hacia las bases asociado a algunas áreas de vidrio esmerilado. Respeta la porción más distal de los senos costofrénicos. Área de condensación de base pleural en segmento basal lateral del lóbulo inferior derecho de 33 mm. Nódulo de 5 mm en segmento anterior del LSD. No se observa derrame pleural. Adenopatías mediastínicas, el mayor mide 13 mm de diámetro menor. Corazón de tamaño normal. Derrame pericárdico leve. Hernia hiatal por deslizamiento.

Impresión:
Enfermedad pulmonar intersticial difusa, sin características típicas de UIP. En el diagnóstico diferencial cabe mencionar una NSIP variedad fibrosa. Condensación periférica del segmento basal lateral que se sugiere controlar y eventual correlación histológica. Aumento de calibre del tronco de la arteria pulmonar sospechoso de hipertensión pulmonar. Nódulo pulmonar del lóbulo medio de naturaleza indeterminada. Leve derrame pericardico. Hernia hiatal.